TC de tórax

Hallazgos:
Traquea y bronquios permeables. En el parénquima pulmonar han aparecido numerosos nódulos bilaterales con diámetros que varían entre 4 y 8 mm., distribuidos al azar, compatibles con metástasis, No se observan focos de condensación. Superficies pleurales normales. Grandes vasos de trayecto normal. Leve dilatación de aorta ascendente, mide 42 mm. Corazón de tamaño normal. Pericardio sin alteraciones. Linfonodos hiliares y mediastínicos de tamaño normal. Fracturas costales izquierdas consolidadas.

Impresión:
Aparición de numerosos nódulos pulmonares bilaterales compatibles con metástasis. Leve dilatación de aorta ascendente. /addendum 9/6/2013 Addendum done by: TPB Addendum: Se compara examen con imágenes de TC de tórax del 20 de junio de 2013. Los numerosos nódulos pulmonares bilaterales compatibles con implantes secundarios descritos actualmente, no han variado significativamente en número ni tamaño respecto a junio de 2013.